Tomografía computada de tórax
Hallazgos: Adecuado contraste de arteria pulmonar y ramas principales. Pequeño defecto de llene periférico en rama arterial pulmonar para el segmento basal anteromedial del lóbulo inferior izquierdo, de menor tamaño que en examen previo. No se observa nuevas imágenes sugerentes de trombos. El tronco de la arteria pulmonar mide 19 mm. Corazón de tamaño conservado, con relación ventrículo derecho- ventrículo izquierdo menor de 1. Trombo en la orejuela derecha, de menor tamaño. Leve derrame pericárdico. Aorta torácica de calibre normal. Linfonodos mediastínicos de tamaño normal. Persiste defecto de llene que compromete las venas yugular interna y el tronco venoso braquiocefálico a derecha. Vía aérea principal permeable. Condensación y atelectasia parcial del lóbulo inferior derecho. Engrosamiento del intersticio axial pulmonar bilateral. Extenso derrame pleural bilateral. No se observa neumotórax. Aumento de densidad del tejido adiposo mediastínico y subcutáneo de la pared torácica sugerentes de edema.
Impresión: Tromboembolismo pulmonar segmentario izquierdo de aspecto residual, sin signos de sobrecarga ventricular derecha. Extenso derrame pleural bilateral y leve derrame pericárdico. Algunos signos de edema intersticial pulmonar. Condensación y atelectasia parcial del lóbulo inferior derecho. Trombosis de venas yugular interna y tronco venoso braquiocefálico derecho. Trombo en orejuela derecha.